Descripción de hallazgos:
Vía aérea principal permeable, con algunas secreciones en la tráquea. Dilatación bronquiolar focal en el segmento basal lateral del lóbulo inferior izquierdo, con secreciones. Leve enfisema pulmonar centroacinar. No se observa focos de condensación. Ha aparecido una opacidad nodular alargada de 7 mm en el segmento posterior del lóbulo superior derecho, posiblemente endobronquial (imagen 149). Nódulo de 3 mm en el segmento anterior del lóbulo superior izquierdo, sin cambios. Pequeños nódulos calcificados bilaterales, benignos. Sin derrame pleural ni adenopatías. Grandes vasos mediastínicos permeables y de calibre normal. Corazón de tamaño normal. Reservorio de quimioterapia subcutáneo pectoral izquierdo con extremo de catéter en vena cava superior. No se observa lesiones óseas destructivas.

Impresión:
Aparición de pequeña opacidad nodular en el lóbulo superior derecho, que puede ser de origen inflamatorio. Enfisema pulmonar.